TOMOGRAFÍA COMPUTADA DE TÓRAX
ANTECEDENTES: Neoplasia de colon. Se compara con tomografía del primero octubre de 1019.
HALLAZGOS: Los nódulos pulmonares descritos previamente no presenta cambios de morfología ni tamaño. No han aparecido otros nódulos. No se observan focos de condensación. Enfisema pulmonar. Superficies pleurales normales. Aorta y arteria pulmonar de calibre conservado. Aterosclerosis aórtica. Vía venosa en el tronco venoso braquiocefálico izquierdo. Corazón de tamaño normal. Linfonodos hiliares y mediastínicos de tamaño normal. Hernia hiatal. Estructura ósea sin cambios.
IMPRESIÓN DIAGNÓSTICA: Nódulos pulmonares sin cambios.